Tomografía computada de tórax
Descripción de hallazgos: Vía aérea principal permeable. No se observan focos de condensación. Moderado retículo bilateral periférico, de distribución predominante subpleural bilateral y también peribroncovascular hacia las bases, asociado a abundantes opacidades en vidrio esmerilado, con mayor compromiso de ambos lóbulos inferiores. Leve engrosamiento de los septos hacia las bases. No se aprecia panal ni bronquiectasias significativas. En adquisición en espiración no se objetiva atrapamiento aéreo categórico. Nódulos pulmonares sólidos de hasta 5 mm en el lóbulo inferior izquierdo, algunos subpleurales. Imágenes quísticas aéreas bilaterales aisladas, de aspecto enfisematoso. Superficies pleurales y pericardio sin alteraciones. Grandes vasos mediastínicos de calibre conservado. Tronco de la arteria pulmonar de 24 mm. Corazón de tamaño normal. Adenopatías paratraqueales inferiores derechas de 13 mm e hiliares bilaterales, a izquierda de hasta 15 mm. Fenómenos erosivos multisegmentarios en articulaciones costo- vertebrales de predominio torácico inferior. También se aprecian fenómenos erosivos en articulación manubrio esternal. Tiroides aumentada de tamaño en forma difusa. Lesión focal hepática hipervascular de 14 mm en segmento VI, no caracterizable en este estudio. Quiste hepático de 12 mm.
Impresión: Enfermedad pulmonar intersticial con predominio del compromiso por vidrio esmerilado difuso y retículo. Pudiera estar el contexto de ¿enfermedad asociada colagenopatía? ¿inducida por fármacos (metotrexato)? Nódulos pulmonares en lóbulo inferior izquierdo, indeterminados. Adenopatías hiliares bilaterales y paratraqueales inferiores derechas. Fenómenos erosivos multisegmentarias en articulaciones costovertebrales y manubrio esternal. Leve enfisema pulmonar. Lesión focal hepática hipervascular, no caracterizable en este estudio. Bocio.